Tomografía computada de tórax

Hallazgos:
Árbol traqueo-bronquial principal permeable. No se identifican imágenes de condensación. Leve retículo en relación a cambios osteofíticos de la columna dorsal. No se observa panalización. Dos pequeños nódulos sólidos de 3 y 5 mm en segmento lateral del lóbulo medio y en segmento anterior del lóbulo superior izquierdo (imagen 123 y 121 respectivamente). Nódulo en la cisura izquierda, de morfología poligonal, con aspecto de linfonodo intrapulmonar. Superficies pleurales y pericardio sin alteraciones. Pequeñas placas cálcicas parietales en aorta descendente y región sinusal. Tronco de la arteria pulmonar de calibre normal, mide 25 mm. No se identifican linfonodos mediastínicos mayores de 10 mm. Esqueleto torácico sin lesiones traumáticas ni destructivas.

Impresión diagnóstica:
Examen sin hallazgos sugerentes de enfermedad pulmonar intersticial difusa. Pequeños nódulos pulmonares, inespecíficos. Ateromatosis aórtica.